Tomografía computada de tórax
Hallazgos: Árbol traqueo-bronquial principal permeable con tubo traqueal en su interior a 48 mm de la carina. Secreciones en la tráquea y en el bronquio fuente izquierdo. Retículo subpleural bilateral de predominio basal asociado a bronquiolectasias por tracción de predominio también basales. No se observa panal. Opacidades en vidrio esmerilado perihiliares y leve engrosamiento septal liso mayor en los lóbulos inferiores. No se observa focos de condensación ni nódulos de carácter sospechoso. Derrame pleural bilateral de moderada cuantía, sin signos de organización, con densidad de agua, asociado a atelectasia parcial de los lóbulos inferiores. Grandes vasos mediastínicos de trayecto y calibre normales. Imagen lineal hipodensa en el lumen de la vena yugular interna derecha. Ateromatosis calcificada aórtico-coronaria. También hay placas de ateroma calcificadas en los troncos supraaórticos, determinando estenosis de aproximadamente 50% del origen de la arteria subclavia izquierda. Pericardio sin alteraciones. Corazón con aumento de tamaño de las cámaras izquierdas. Adelgazamiento del tercio apical de la pared del VI, con una imagen lineal hipodensa subendocárdica, de aspecto secuelar isquémico. Calcificación del anillo mitral. No se observa linfonodos mediastínicos mayores a 10 mm de diámetro. Esqueleto torácico sin lesiones. Dos sondas enterales, con extremos avanzados a abdomen. Catéter central derecho con extremo distal en vena cava superior.
Impresión: Signos de enfermedad pulmonar intersticial fibrótica, con patrón de probable UIP, con elementos de edema pulmonar sobreagregados. Derrame pleural bilateral moderado. Ateromatosis aortico-coronaria y de troncos supraaórticos. Pequeño trombo de aspecto reciente en vena yugular interna derecha. Dilatación de cámaras cardíacas izquierdas y cambios de aspecto secuelar isquémico en el VI.